Informe de TC de tórax
Descripción de hallazgos: Examen técnicamente adecuado, con buena opacificación de la arteria pulmonar y sus ramas. Se observa un defecto de llene en arteria interlobar y origen de arteria segmentaria de la língula y arteria segmentaria basal ántero-medial del pulmón izquierdo. Tronco de la arteria pulmonar de 33 mm de diámetro. Relación VD/VI < 1. Grandes vasos mediastínicos sin alteraciones. Linfonodos mediastínicos de tamaño conservado. Corazón de tamaño normal. Superficies pleurales y pericardio sin alteraciones. Árbol traqueo-bronquial principal permeable. Pulmones adecuadamente insuflados, sin imágenes de condensación ni nódulos. Atelectasia subsegmentaria en el lóbulo medio. Esqueleto torácico sin lesiones.
Impresión: Tromboembolismo pulmonar de arteria interlobar y segmentarias izquierdas. Leve dilatación del tronco de la arteria pulmonar.